Tomografía computada de tórax

Hallazgos:
Tráquea y bronquios permeables y de calibre normal. Leve a moderado derrame pleural bilateral, simétrico. Condensación subpleural basal posterior bilateral asociado al derrame. Pequeña condensación en el lóbulo medio. Engrosamiento de septos interlobulillares mayor en la mitad superior de ambos pulmones, de contorno liso asociado a engrosamiento bronquial difuso. La arteria pulmonar principal mide 2,7. Corazón aumentado de tamaño. Pericardio sin alteración. Linfonodos mediastínicos levemente aumentados de tamaño.

Impresión:
Hallazgos de insuficiencia cardiaca. Derrame pleural bilateral. Cardiomegalia. Pequeña condensación en el lóbulo medio.